TC de tórax
Hallazgos: Examen técnicamente adecuado, con buena opacificación de la arteria pulmonar y sus ramas principales. Pequeño defecto de llene en una rama subsegmentaria del segmento basal posterior del lóbulo inferior izquierdo, sugerente de tromboembolismo. Tronco de la arteria pulmonar de 27 mm de diámetro. Cámaras cardiacas de tamaño conservado, con relación VD/VI < 1. Grandes vasos mediastínicos de calibre conservado. Algunas placas ateromatosas hipodensas parcialmente calcificadas en el arco aórtico y porción descendente. No se observan linfonodos mediastínicos mayores de 10 mm. Derrame pleural laminar bilateral. No se observa derrame pericárdico. Vía aérea central permeable Leve enfisema pulmonar paraseptal y mínimo centroacinar, de predominio en lóbulos superiores. Pulmones poco insuflados, con ascenso del hemidiafragma derecho. No se identifican imágenes de condensación. Atelectasias subsegmentarias en ambas bases pulmonares. Pequeños nódulos pulmonares visualizados en parénquima expandido, menores de 5 mm, sin cambios. Esqueleto torácico sin lesiones. Nódulo tiroideo derecho hipodenso de 21 mm.
Impresión: Tromboembolismo pulmonar , sin signos de sobrecarga ventricular derecha. Leve enfisema pulmonar. Pequeños nódulos pulmonares visibles, sin cambios. Derrame pleural laminar bilateral con atelectasias subsegmentarias bibasales. Ateromatosis aórtica. Nódulo tiroideo derecho.